Tomografía computada de tórax
Descripción de hallazgos: Vía aérea principal permeable. Atelectasias subsegmentarias y fenómenos hipoventilatorios bibasales. No se observa imágenes de condensación ni nódulos pulmonares sospechosos. Superficies pleurales y pericardio sin alteraciones. Corazón de tamaño conservado, calcificaciones coronarias. Grandes vasos mediastínicos y troncos supra aórticos de calibre y trayecto normal. Calcificaciones parietales aisladas del arco aórtico. No se observa linfonodos mediastínicos mayores de 10 mm. Linfonodo retrocrural derecho de 9 mm de diámetro menor. No se observa derrame pleural. Esqueleto torácico sin lesiones de aspecto agresivo.
Impresión: Atelectasia bibasales subsegmentarias. Adenopatía retrocrural derecha.